Informe de TC de tórax

Descripción de hallazgos:
Examen con buena opacificación de la arteria pulmonar y sus ramas, leve artefacto por movimiento cardiaco. No se observan defectos de llene en el árbol arterial pulmonar compatibles con trombos. Tronco de la arteria pulmonar de diámetro normal. Cámaras cardiacas de tamaño conservado, con relación VD/VI < 1. Grandes vasos mediastínicos de calibre normales, algunas placas de ateromatosis cálcica aórtica. No se observan linfonodos mediastínicos aumentados de tamaño. Superficies pleurales y pericardio sin alteraciones. Árbol traqueo-bronquial principal permeable. Pulmones adecuadamente insuflados, sin imágenes de condensación ni nódulos sospechosos. Pequeño nódulo calcificado de 4 mm en segmento basal lateral del lóbulo inferior izquierdo. Pequeñas bandas atelectásicas basales izquierdas. Leve enfisema paraseptal. Esqueleto torácico sin lesiones.

Impresión diagnóstica:
Examen sin evidencias de tromboembolismo pulmonar. Bandas atelectásicas basales izquierdas.